TC DE TÓRAX
HALLAZGOS: Prácticamente se han resuelto los focos de condensación nodulares bilaterales, persistiendo en su lugar finas imágenes en banda y en vidrio esmerilado asociadas a leve dilatación bronquiolar. No han aparecido otros nódulos ni focos de condensación. Se ha resuelto el derrame pleural bilateral. Linfonodos mediastínicos de tamaño normal. Leve cantidad de líquido pericárdico. Corazón y vasos del mediastino sin cambios. Sin lesiones óseas de carácter agresivo. Resto del estudio sin variaciones.